TC de tórax
Descripción de hallazgos: Se logra adecuada concentración del medio de contraste a nivel del tronco de la arteria pulmonar. No se identifican defectos de llenado sugerente de trombos. Grandes vasos mediastínicos de trayecto y calibre normal. Corazón de tamaño normal. La relación entre ventrículo derecho y ventrículo izquierdo es menor a 1. Árbol tráqueo-bronquial principal permeable. Pulmones bien insuflados, sin imágenes de condensación. Se observan múltiples nódulos pulmonares bilaterales, los que han aumentado de tamaño respecto a examen anterior, los de mayor tamaño se ubican en segmento basal antero medial del LII mide 14 mm (medía 9 mm)y segmento apicoposterior del LSI mide 11 mm (medía 9 mm). No se observa derrame pleural. No se observa linfonodos mediastínicos aumentados de tamaño.
Impresión: Múltiples nódulos pulmonares que han aumentado de tamaño respecto a examen previo.